TOMOGRAFÍA COMPUTADA DE TÓRAX

HALLAZGOS:
Árbol traqueo bronquial principal permeable. Pulmones adecuadamente insuflados, sin imágenes de condensación. Nódulo en el segmento superior del lóbulo inferior izquierdo que respecto a examen previo del 30/04/2015 permanece de similar tamaño, sin embargo en este estudio impresiona como un nódulo calcificado benigno (imagen 83). No han aparecido nuevos nódulos. Bandas densas basales izquierdas, compatibles con atelectasias subsegmentarias sin cambios. Opacidad en vidrio esmerilado en lóbulo inferior izquierdo, presente en exámenes previos, sin cambios. Corazón de tamaño conservado. Vasos mediastínicos de trayecto y calibre conservado. Calibre de la arteria pulmonar mide 23 mm y la aorta ascendente 35 mm. No se observan linfonodos mediastínicos aumentados de tamaño. No se observa lesiones óseas destructivas. Reservorio subcutáneo pectoral derecho, con extremo distal de catéter en aurícula derecha.

IMPRESIÓN:
Sin evidencia de diseminación torácica. Nódulo benigno en LII.